TC de tórax

Hallazgos:
Aorta torácica permeable y de calibre normal en todos sus segmentos, no se observa flap de disección, hematoma intramural ni placas ateromatosas significativas. Tampoco zonas de estenosis. Troncos supraaórticos permeables y de calibre normal en sus porciones visibles. Tronco arterial pulmonar de calibre normal, sin trombos en sus ramas principales. Corazón de tamaño normal, no se observa derrame pericárdico. No se identificaron adenopatías ni derrame pleural. Pequeño nódulo hipodenso tiroideo derecho. Vía aérea principal permeable. Pequeños engrosamientos pleuroparenquimatosos apicales bilaterales, inespecíficos. No se observa condensaciones. Nódulos pulmonares sólidos en lóbulos inferiores (al menos 10), el mayor de 5 mm en el segmento basal anteromedial del lóbulo inferior izquierdo. Sin lesiones óseas de carácter agresivo.

Impresión:
Pequeños nódulos pulmonares bilaterales de naturaleza indeterminada.